Informe de TC de tórax

Descripción de hallazgos:
Tráquea y bronquios de calibre normal, permeables. Escasas bronquiectasias cilíndricas en ambos lóbulos inferiores, sin cambios. Algunos tapones mucosos bronquiolares bilaterales. El patrón de atenuación en mosaico y las áreas de atrapamiento aéreo leve no han variado. No se observa signos de enfermedad intersticial fibrosante. No se evidencia derrame pleural. Corazón de tamaño y configuración normal. Pericardio fino Arteria pulmonar de calibre normal. Aorta calibre y trayecto normales. Troncos vasculares supraaórticos de calibre normal, con pequeña placa calcificada en tronco braquiocefálico. No se han agregado adenopatías. Esófago no dilatado. Esteatosis hepática difusa.

Impresión:
Discretos signos de enfermedad de la vía aérea (bronquiectasias cilíndricas, mosaico y leve atrapamiento aéreo). Sin evidencias de enfermedad intersticial fibrosante Esteatosis hepática difusa.